TC de tórax

Hallazgos:
La cánula de traqueostomía se observa bien situada. A nivel de la región media del ingreso de la cánula se observa una disminución relativa del calibre transversal de la traquea la que mide 1,1 cm. a este nivel. Inmediatamente adyacente a esta zona se aprecia un pequeño divertículo que muestra mínima cantidad de aire y que mide 3 mm. No se observan engrosamientos nodulares de la traquea ni de la región laringea. Linfonodos locales de tamaño normal. Luego de la inyección de contraste endovenoso no se observan extravasación ni malformaciones. En el mediastino los grandes vasos presentan configuración calibre conservado. Corazón de tamaño normal. No se observan adenopatías mediastínicas ni supraclaviculares. En el parénquima pulmonar se aprecian escasas opacidades lineales en los lóbulos superiores con algunos bronquios dilatados, hallazgo inespecífico. No se observan nódulos pulmonares. Incidentalmente se aprecia aneurisma de aorta abdominal infrarrenal parcialmente trombosado de 5.4 cm de diámetro mayor y de ambas arterias ilíacas con mayor diámetro a izquierda (2,5 cm.) que compromete también la ilíaca interna izquierda y que muestra un diámetro de 2,7 cm.

Impresión:
Traqueostomía. Leve disminución de calibre de la traquea a la altura de la traqueostomía asociado a un muy pequeño divertículo lateral. Aneurisma de aorta abdominal infrarrenal y de arterias ilíacas como hallazgo incidental.